Informe de TC de tórax
Antecedentes: Nódulos pulmonares.
Hallazgos: Tráquea y bronquios permeables. Granulomas calcificados en ambos lóbulos superiores, asociado a opacidades lineales cicatriciales y ocupación bronquial por secreciones. En la língula y a la altura de la cisura mayor de la base izquierda se observan dos nódulos uno de 10 mm y otro de 18 mm, periféricos, de contornos bien definidos y con calcificación concéntrica, de apariencia benigna. No se identifican nódulos sospechosos. No se identifican focos de condensación. Superficies pleurales normales. Aorta torácica y arteria pulmonar de calibre conservado. Corazón de tamaño normal. Linfonodos mediastínicos e hiliares de tamaño normal, algunos de ellos calcificados. Estructura ósea sin lesiones destructivas o infiltrativas.
Impresión: Granulomas calcificados bilaterales y bandas parenquimatosas cicatriciales. Nódulos pulmonares izquierdos de apariencia benigna, secuelares.